Antecedentes clínicos:
Obs tromboembolismo pulmonar.

Hallazgos:
En el territorio vascular pulmonar no se observan defectos de llene que sugieran trombos. El tronco de la arteria pulmonar de calibre normal, mide 25 mm. Corazón de tamaño normal, sin signos sobrecarga derecha. Aorta de trayecto y calibre conservado. Vía aérea permeable. Enfisema pulmonar leve a moderado. Bula apical derecha de 34 mm. Opacidades en vidrio esmerilado y leve condensación multifocal bilateral, que comprometen todos los lóbulos, asociado leve retículo intralobulillar y algunas opacidades lineales. Atelectasias en segmentos basales posteriores y laterales de los lóbulos inferiores. Mínima cantidad líquido pleural derecho. Linfonodos mediastínicos e hiliares de tamaño normal. Esófago de grosor conservado. Estructura ósea sin lesiones destructivas o infiltrativas.

Impresión:
Examen sin evidencia de tromboembolismo pulmonar. Opacidades en vidrio esmerilado y de condensación multifocales altamente sospechosas de neumonía covid. Enfisema pulmonar.